TC de tórax

Antecedentes:
DHC descompensado. Se compara con Angiotac del 30/05/2020.

Hallazgos:
Examen limitado por artefacto de movimiento, en estas condiciones se observa: Catéter de hemodiálisis con extremo distal en aurícula derecha sin variación. Árbol traqueo-bronquial principal permeable. Opacidades en vidrio esmerilado difusas con engrosamiento septal de aspecto congestivo. Foco de condensación en el lóbulo no presente en estudio previo. Moderado - severo derrame pleural derecho, de mayor cuantía respecto estudio previo, con atelectasia completa del lóbulo inferior ipsilateral. Ha aparecido derrame pleural laminar a izquierda. No se identifica neumotórax. Corazón aumentado tamaño. Ateromatosis coronaria sin variación. Grandes vasos mediastínicos de calibre normal, con origen bovino del arco aórtico como variante de la normalidad. Ateromatosis del arco aórtico sin cambios. Persisten sin variación las adenopatías paraaórticas de hasta 11 mm de diámetro menor. Espondilosis dorsal.

Impresión diagnóstica:
Foco de condensación en el lóbulo medio, no presente en estudio previo. Signo de congestión pulmonar. Moderado-severo derrame pleural derecho, de mayor cuantía, con atelectasia completa del lóbulo inferior ipsilateral. Derrame pleural laminar izquierdo. Cardiomegalia. Ateromatosis aorto-coronaria sin cambios. Adenopatía paraaórtica sin variación. Espondilosis dorsal.